Tomografía computada de tórax
Hallazgos: Artefacto por movimiento respiratorio, mayor hacia las bases. Adecuado contraste de la arteria pulmonar y sus ramas, no se observa defectos de llene sugerentes de trombos. Tronco arterial pulmonar de calibre normal. Corazón aumentado de tamaño a expensas de las cavidades izquierdas. Aneurisma del septo interauricular, de aproximadamente 13 mm de profundidad. Calcificaciones en arterias coronarias. No se observa derrame pleural ni pericárdico. Aorta de calibre normal, con placas de ateroma calcificadas parietales. No se observa adenopatías. Vía aérea principal permeable, con secreciones en el lumen de la tráquea. Tenues opacidades en vidrio esmerilado en la base derecha, una de ellas nodular de aproximadamente 11 mm (imagen 241). Imagen densa alargada la língula, inespecífica. Marcapasos en región pectoral izquierda, con extremos de electrodos en orejuela derecha y tercio apical del VD. Aumento de volumen y densidad de las partes blandas adyacentes a la unidad generadora, con algunas burbujas de gas. No se observa lesiones óseas de aspecto agresivo. Nódulos hipodensos renales izquierdos, el mayor exofítico de 7,2 cm, posiblemente quistes. Quistes parapiélicos renales derechos. Imagen lineal hiperdensa a nivel del conducto cístico, que puede ser mejor caracterizada con ultrasonido.
Impresión diagnóstica: Sin evidencias de tromboembolismo pulmonar. Dilatación de cámaras cardíacas izquierdas. Ateromatosis aortocoronaria. Opacidades en vidrio esmerilado basales derechas, inespecíficas, pudieran ser de origen inflamatorio.